Tomografía computada de tórax
Hallazgos: Vía aérea principal permeable. Leve engrosamiento bronquial Atenuación en mosaico bilateral, mayor en lóbulos inferiores, con menor calibre de vasos en las áreas de menor atenuación. No se observan focos de condensación ni nódulos sospechosos. Bandas atelectásicas bilaterales. No se identifica derrame pleural ni pericárdico. Corazón aumentado de tamaño. Grandes vasos mediastínicos de calibre normal. Hipodensidad del aspecto distal de la vena subclavia derecha. No se identifican linfonodos mayores de 10 mm. Nódulos y masas bilaterales en la pared torácica con densidad de partes blandas, que se extienden a la pleura parietal y tejido adiposo extrapleural vecinos. Además, ocasionan destrucción costal, vertebral y esternal, destacando una masa que determina lisis del aspecto posterior del 5° arco costal posterior derecho, los elementos posteriores ipsilaterales del cuerpo vertebral T5, invade y estenosa el canal medular vecino. Osteopenia difusa, asociado a múltiples lesiones óseas líticas de aspecto agresivo. Nódulo tiroideo hipodenso en el lóbulo izquierdo de 15 mm.
Impresión diagnóstica: Osteopenia difusa, asociado a múltiples lesiones osteolíticas con características agresivas, posiblemente secundarias. Signos de enfermedad de vía aérea pequeña Cardiomegalia. Nódulo tiroideo en el lóbulo izquierdo.